TC de tórax
Descripción de hallazgos: Árbol traqueo-bronquial principal permeable. Opacidades en vidrio esmerilado bilaterales, de distribución periférica en todos los lóbulos pulmonares, algunas de ellas condensante de predominio hacia el aspecto posterior y ambas bases. También se identifican bandas pleuroparenquimatosas de predominio bibasales y bronquiectasias por tracción de los segmentos basales posteriores de ambos lóbulos inferiores. Superficies pleurales y pericardio sin alteraciones. Corazón de tamaño normal. Grandes vasos mediastínicos de calibre normal. Linfonodo paratraqueal izquierdo de 10 mm de diámetro menor, de aspecto reactivo. No se identifican linfonodos mediastínicos mayores a 10 mm. Esqueleto torácico sin lesiones infiltrativas ni traumáticas evidentes.
Impresión diagnóstica: Hallazgos altamente sugerentes de Neumonía COVID-19.